Informe de TC de tórax

Hallazgos:
Tubo traqueal con extremo distal a 18 mm de la carina. Moderada cuantía de secreciones en tráquea distal y bronquio fuente derecho. Engrosamiento de las paredes bronquiales de predominio en lóbulos inferiores, con tapones mucosos. Disminución de volumen de lóbulos inferiores con bandas atelectásicas. Opacidades en vidrio esmerilado y pequeñas condensaciones en la periferia de los segmentos más posteriores de ambos lóbulos inferiores, y en menor media, de los superiores. No se observa nódulos pulmonares sospechosos evidentes. Superficies pleurales sin alteraciones. Corazón de tamaño normal. Calcificaciones coronarias. Leve derrame pericárdico. Dilatación de la aorta ascendente hasta 40 mm. Elongación de la aorta con placas cálcicas en su pared. No se observa adenopatías mediastínicas. Pequeña hernia hiatal. Algunos signos de daño hepático crónico y nefropatía médica. No se observa lesiones óseas de aspecto agresivo. Cambios degenerativos multisegmentarios de la columna cérvico-dorsal, con leve acuñamiento anterior de cuerpos dorsales medios y bajos.

Impresión:
Hallazgos concordantes con neumonía secundaria a aspiración. Tubo traqueal en posición baja. Leve derrame pericárdico. Dilatación de la aorta ascendente. Ateromatosis aortocoronaria. Signos de daño hepático y nefropatía crónica.